Hallazgos: Árbol tráqueo-bronquial principal permeable. Grandes vasos mediastínicos de trayecto y calibre normal. Tenues calcificaciones parietales a nivel del arco aórtico y coronaria descendente posterior. Pulmones hiper insuflados, sin imágenes de enfisema, condensación ni nódulos. Fina atelectásica lineal en la língula. Imagen quística en segmento apicoposterior del LSI, de 8 mm. No se observa derrame pleural. No se observa linfonodos mediastínicos aumentados de tamaño. Corazón de tamaño normal. Incidentalmente en abdomen superior se identifican un linfonodo aumentado de tamaño, adyacente al tronco celiaco y hernia en la pared abdominal a nivel de la línea media supra-umbilical con contenido de tejido adiposo.
Impresión: Quiste pulmonar izquierdo. Fina Atelectasia lingular. Ateromatosis cálcica de la aorta y coronaria descendente posterior.